Tomografía computada de tórax
Hallazgos: Han aparecido opacidades focales centrolobulillares en ambos lóbulos superiores, con mayor profusión de ellas en el LSD, en algunas zonas parcialmente confluentes. No se observan nódulos pulmonares sospechosos. No se observan signos sugerentes de enfermedad intersticial. Tronco de la arteria pulmonar de calibre dentro de rangos normales. Discreta dilatación de la aorta ascendente. Abundantes placas calcificadas aórtica. No se observa linfonodos mediastínicos aumentados de tamaño. Dilatación del esófago.
Impresión diagnóstica: Los hallazgos descritos son compatibles con un cuadro inflamatorio infeccioso.